Informe de TC de tórax
Descripción de hallazgos: Tráquea permeable, de calibre conservado. No se observa el bronquio para el lóbulo medio, el cual posiblemente está ocupado por secreciones. Atelectasia completa de este lóbulo. En el lóbulo superior derecho se observan opacidades en vidrio esmerilado de distribución centrolobulillar y en el lóbulo inferior derecho un aumento de densidad en vidrio esmerilado difuso asociado a algunos focos de relleno alveolar. Quiste enfisematoso en el lóbulo superior izquierdo. No se observa derrame pleural. Grandes vasos de trayecto y calibre conservado. La aorta ascendente mide 35 mm y la descendente 28 mm. El tronco de la arteria pulmonar principal mide 29 mm. Corazón aumentado de tamaño a expensas principalmente de las aurículas. Pericardio sin alteraciones. Linfonodos mediastínicos e hiliares de tamaño normal. Cálculos vesiculares como hallazgo incidental.
Impresión diagnóstica: Atelectasia completa del lóbulo medio con ocupación del bronquio para éste, posiblemente por secreciones o sangre. Densas opacidades en vidrio esmerilado en el lóbulo inferior derecho y en menor magnitud en el lóbulo superior sospechoso de una hemorragia pulmonar. Cardiomegalia.